ANTECEDENTES: Derrame pleural. Tumor pulmonar. Insuficiencia cardíaca descompensada. Se dispone examen del 2013.
HALLAZGOS: Pulmones poco insuflados, con adquisición en espiración y artefacto de movimiento respiratorio, que disminuye la calidad de imagen. Tráquea permeable. Masa pulmonar sólida en el segmento apical del lóbulo superior derecho de 34 x 38 mm de bordes espiculados y que retrae la pleura adyacente. Asociado a múltiples nódulos sólidos bilaterales (al menos 7), el más grande de ellos de 10 mm de diámetro, de bordes mal definidos (imagen 73) peribroncovascular en el segmento anterior del lóbulo superior izquierdo. Atelectasia de ambos lóbulos inferiores y aumento de grosor septal liso bilateral basal leve. Moderado derrame pleural bilateral mayor a derecha, no loculado. Pericardio fino. Corazón de tamaño normal. Finas calcificaciones coronarias. Grandes vasos mediastínicos de calibre normal. Tronco arteria pulmonar de 29 mm de diámetro. Ateromatosis aórtica calcificada. Catéter venoso central yugular derecho con extremo en vena cava superior. Linfonodo paratraqueal inferior derecho de 11 mm subcarinal de 13 mm, algunos están tenuemente calcificados. Fracturas costales antiguas de la 5ª a la 8ª costilla y 11°y 12° costillas izquierdas, no se identifican otras lesiones óseas traumáticas ni destructivas en el esqueleto torácico. En las porciones visible del abdomen destaca hígado de bordes lobulados con aumento del tamaño del lóbulo caudado y aumento tamaño sus cisuras, sugerente de daño hepático crónico. Calcificaciones gruesas hepáticas y esplénicas.
IMPRESIÓN: Derrame pleural moderado bilateral mayor a derecha. Adenopatías paratraqueal inferior derecha y subcarinal. Ateromatosis aórtica y coronaria.